DESCRIPCIÓN DE HALLAZGOS: Artefacto de movimiento respiratorio. Se obtiene adecuada opacificación de la arteria pulmonar y sus ramas, no observando defectos de llene en el árbol arterial pulmonar principal compatibles con trombos. El tronco de la arteria pulmonar mide 33 mm. Cámaras cardiacas de tamaño conservado, con adecuada relación ventricular. Imagen sugerente engrosamiento irregular del pericardio hacia su aspecto anterior con a adenopatías adyacentes de hasta 13mm. Leve derrame pericárdico. Aorta torácica de calibre normal. Ateromatosis cálcica del arco aórtico y en subclavia izquierda. Gran masa - conglomerado de adenopatías de contornos algo lobulados y mal definidos en pared torácica anterolateral - región axilar derecha, que mide al menos 92 x 86mm sus ejes axiales mayores. Además se aprecian múltiples adenopatías axilares bilaterales, de mayor tamaño y con tendencia a confluir de hasta 39mm y otras de menor tamaño cervicales bajas, en cadena mamaria interna derecha y peritoneales. Múltiples adenopatías mediastínicas paratraqueales e hiliares bilaterales, subaórtica, prevasculares y subacrinales de hasta 17mm. Derrame pleural de moderada a severa cuantía a derecha que determina atelectasia completa del lóbulo inferior izquierdo y parcial de lóbulos medio e inferior derecho. Existe realce heterogéneo del parénquima pulmonar colapsado a derecha. Leve derrame pleural izquierdo, con atelectasias subsegmentarias. Árbol traqueo bronquial principal permeable, con secreciones en tráquea y ocupación de bronquios intermedio y del lóbulo inferior derecho. El parénquima pulmonar ventilado presenta algunas consolidaciones de morfología nodular y bordes irregulares, con atenuación de partes blandas. Los focos nodulares de mayor tamaño miden 28 mm y 21mm, y se ubican en relación a la cisura izquierda y en el segmento medial del lóbulo medio respectivamente. En particular, un nódulo subpleural que era visible en el segmento basal anteromedial del lóbulo inferior izquierdo en tomografía de abdomen del 9 de abril de 2020, actualmente se observa de mayor tamaño y mide 17 x 19 mm (antes 8 x 18mm). No se observan lesiones agresivas evidentes en esqueleto torácico. Hemangioma en cuerpo vertebral dorsal medio. Aumento de tamaño del lóbulo tiroideo izquierdo a expensas de un gran nódulo de 36 mm, con extensión al tórax. Nódulos mamarios derechos. También se aprecian algunos nódulos sólidos hipervasculares en el plano dermo epidérmico y subcutáneo, por ejemplo uno visible parcialmente en la pared tóracoabdominal lateral derecha asocia engrosamiento y solución solución de continuidad del plano cutáneo. También existe otro nódulo sólido dermo epidérmico de 26mm en los cuadrantes externos de la mama izquierda. y otro de 26mm en la mama izquierda.
IMPRESIÓN: Examen negativo para tromboembolismo pulmonar. Gran masa axilar - conglomerado de adenopatías de la pared torácica y región axilar derecha de aspecto neoplásico. Múltiples adenopatías mediastínicas e hiliares bilaterales, cervicales y axilares. Nódulos pulmonares bilaterales, que pueden corresponder compromiso secundario. Particularmente un nódulo del lóbulo inferior izquierdo muestra crecimiento respecto a estudio previo disponible. Derrame pleural bilateral, siendo moderado - severo a derecha, donde asocia atelectasia completa del lóbulo inferior. Engrosamiento pericárdico y leve derrame con algunas adenopatías adyacentes ¿compromiso secundario?. Dilatación del tronco de la arteria pulmonar. Ateromatosis aórtica y de vasos supraaórticos. Nódulo tiroideo izquierdo con extensión intratorácica.